TC de tórax
Hallazgos: Árbol tráqueo-bronquial principal permeable. Engrosamiento de las paredes de los bronquios de segmentos basales posterior y lateral del lóbulo inferior derecho. Opacidades centrolobulillares en árbol en brote en el segmento basal posterior del LID, confluentes asociadas a un foco de consolidación periferico. Atelectasia subsegmentaria del lóbulo inferior izquierdo. Nódulo arciforme de 3 mm del segmento apicoposterior del LSI, sin variación de tamaño. Los nódulos sólidos de 2 mm del segmento apicoposterior del LSI, de 2 mm del segmento apical del LSD, de 5 mm subpleural en el segmento medial del LM y de 5 mm del segmento basal anterior del LID no muestran cambios. Derrame pleural laminar a derecha. No se observa linfonodos mediastínicos aumentados de tamaño. Grandes vasos mediastínicos de trayecto y calibre normal. Corazón de tamaño normal, sin derrame pericárdico.
Impresión: Nódulos pulmonares sin cambios significativos. Signos de bronquiolitis infecciosa y pequeño foco neumónico basal derecho, asociado a derrame laminar.